TC DE TÓRAX
DESCRIPCIÓN DE HALLAZGOS: Nódulo espiculado de 2,1 cm de diámetro en el segmento basal lateral del lóbulo inferior izquierdo. Presenta algunos tractos lineales que alcanzan hasta la superficie pleural. Nódulo mixto (componente sólido y en vidrio esmerilado) en el segmento ápico-posterior del lóbulo superior izquierdo de aproximadamente 1,9 cm de diámetro. También presenta algunos tractos lineales hacia la superficie pleural. En este segmento se observa otra opacidad nodular en vidrio esmerilado de 10 mm de diámetro. En mediastino medio se observa un linfonodo precarinal de 10 mm de diámetro en el eje menor y 12 mm en el eje mayor. Las estructuras vasculares mediastínicas no presentan alteraciones. El árbol bronquial principal se observa permeable. Calcificaciones en arterias coronarias. Cámaras cardiacas de tamaño normal. No se observa derrame pericárdico. Pequeña hernia diafragmática posterior derecha con contenido adiposo.
IMPRESIÓN DIAGNÓSTICA: Nódulo sólido espiculado del lóbulo inferior izquierdo y nódulo mixto del lóbulo superior izquierdo, ambos altamente sospechosos de malignidad. Adenopatía mediastínica precarinal. Ateromatosis cálcica coronaria.